INFORME DE TC DE TÓRAX

HALLAZGOS:
Árbol traqueo-bronquial principal permeable. No se observa foco de condensación ni nódulos sospechosos. No se observa derrame pleural ni pericárdico. Corazón de tamaño normal. Grandes vasos mediastínicos de calibre conservado. Ateromatosis aórtica. Linfonodos mediastínicos menores de 10 mm. Esqueleto torácico sin lesiones destructivas. Cambios degenerativos en la columna dorsal. Vesícula biliar con cálculos calcificados en su interior de hasta 9 mm.

IMPRESIÓN:
Ateromatosis aórtica. Colecistolitiasis.